Tomografía computada de tórax
Hallazgos: Examen técnicamente adecuado. Se observan múltiples defectos de llene en el árbol arterial pulmonar compatibles con trombos, con compromiso de ambas ramas principales, prácticamente todas las segmentarias y algunas subsegmentarias . Tronco de la arteria pulmonar de 33mm de diámetro. Cámaras cardiacas de tamaño conservado, con relación VD/VI mayor a 1. Grandes vasos mediastínicos sin alteraciones. No se observa linfonodos mediastínicos aumentados de tamaño. Superficies pleurales y pericardio sin alteraciones. Árbol traqueo-bronquial principal permeable. Pulmones adecuadamente insuflados, sin imágenes de condensación ni nódulos mayores a 4 mm.
Impresión: Tromboembolismo pulmonar masivo bilateral Signos de sobrecarga del ventrículo derecho y aumento del diámetro de la arteria pulmonar.